Informe de TC de tórax

Hallazgos:
Árbol traqueo-bronquial principal permeable. No se identifican imágenes de condensación ni nódulos sospechosos. Bandas atelectasias subsegmentaria en ambos lóbulos inferiores y língula. Mínimo retículo subpleural en áreas de declive, posiblemente por hipoventilacion. Superficies pleurales y pericardio sin alteraciones. Corazón de tamaño normal. Extensa ateromatosis coronaria. Ateromatosis del arco y segmento descendente de la aorta. Ateromatosis de vasos supraaórticos. Disminución de calibre del segmento visible de la vena yugular derecha, vena braquiocefálica y subclavia ipsilateral, con escasa opacificación con el medio contraste del segmento subclavio y braquiocefálico ipsilateral. Presencia de vasos colaterales en la región cervical baja y de la pared torácica, mayor a derecha y hacia anterior. Resto de grandes vasos mediastínicos trayecto y calibre normal. No se identifican linfonodos mediastínicos aumentado de tamaño. Esqueleto torácico sin lesiones óseas de aspecto agresivo.

Impresión:
Trombosis de vena yugular, braquiocefálicas y subclavia derecha. Vasos colaterales cervicales bajos y de pared torácica. Ateromatosis aortocoronaria y vasos supraaórticos.